TOMOGRAFÍA COMPUTADA DE TÓRAX

DESCRIPCIÓN DE HALLAZGOS:
Árbol traqueobronquial principal permeable. Parénquima pulmonar sin imágenes de condensación ni nódulos sospechosos. Superficies pleurales y pericardio sin alteraciones. Corazón de tamaño normal. Grandes vasos mediastínicos de trayecto y calibre normales. No se observa linfonodos mediastínicos aumentados de tamaño. No se aprecia lesiones óseas traumáticas ni destructivas.

IMPRESIÓN:
Estudio sin evidencia de diseminación torácica de primario conocido.